TC de tórax
Hallazgos: El examen logra adecuada opacificación de la arteria pulmonar y sus ramas segmentarias. Se observa defectos de llene sugerentes de trombos ocupando el lumen de la porción distal de la arteria pulmonar derecha, que se extiende hacia las ramas lobares superior e intermedia, comprometiendo hasta las ramas para los segmentos basales posterior y lateral del LID. Arteria pulmonar de calibre normal, midiendo 23 mm a nivel de la bifurcación. Cámaras cardiacas de tamaño normal, sin desviación septal y con relación VD/VI menor a 1. Grandes vasos mediastínicos de calibre y trayecto normales. Árbol tráqueo-bronquial principal permeable. Pulmones bien insuflados, sin imágenes de condensación. No se observa derrame pleural. Algunos linfonodos mediastínicos de hasta 6 mm en localizaciones pretraqueal, carinal y ventana aorto-pulmonar.
Impresión: TEP de la arteria pulmonar derecha y ramas para LSD y LID, sin signos de sobrecarga ventricular derecha.